TC DE TÓRAX

HALLAZGOS:
Artefacto por movimiento respiratorio, mayor hacia las bases y adquisición en espiración, lo que degrada la calidad de imagen. Buena opacificación de la arteria pulmonar y sus ramas. No se observa defectos de llene en el árbol arterial pulmonar compatibles con trombos. Tronco de la arteria pulmonar aumento de calibre, mide 31 mm de diámetro. Cámaras cardiacas de tamaño aumentado, con relación VD/VI mayor de 1. Calcificaciones coronarias. Restantes vasos mediastínicos sin alteraciones. No se observa linfonodos mediastínicos aumentados de tamaño. Derrame pleural bilateral laminar. Árbol traqueo-bronquial principal permeable. Atelectasias bibasales y en la língula. No se observa focos de condensación ni nódulos sospechosos. No se identifica elementos de edema intersticial. Esqueleto torácico sin lesiones infiltrativas. Tiroides aumentada de tamaño, con leve extensión del lóbulo izquierdo al mediastino superior, con algunos nódulos bilaterales, el mayor parcialmente calcificado a derecha de 13 mm. Pequeña hernia hiatal por deslizamiento.

IMPRESIÓN DIAGNÓSTICA:
Examen sin evidencias de tromboembolismo pulmonar. Algunos signos de hipertensión pulmonar. Ateromatosis coronaria. Bocio nodular. Hernia hiatal.